TOMOGRAFÍA COMPUTADA DE TÓRAX

DESCRIPCIÓN DE HALLAZGOS:
Traquea y bronquios permeables, de calibre normal. Leve engrosamiento bronquial bilateral mayor en los lóbulos inferiores. Pequeño foco de vidrio esmerilado y relleno alveolar periférico en el LII, inespecífico. Bandas atelectásicas basal posteriores bilaterales. No se observa derrame pleural. Grandes vasos del mediastino de trayecto y calibre conservado. El tronco de la arteria pulmonar mide 25 mm. No se observan defectos de lleno en el territorio vascular pulmonar que sugieran trombos. Aterosclerosis aórtica. Corazón de tamaño normal. La relación VD - VI es menor de 1. No se observan linfonodos hiliares o mediastínicos aumentados de tamaño. No se observan lesiones óseas.

IMPRESIÓN:
Signos inflamatorios bronquiales. Pequeño foco de condensación periférico en el LII, inespecífico. Bandas atelectásicas basales posteriores. Aterosclerosis aórtica.